Informe de TC de tórax

Descripción de hallazgos:
Árbol traqueo-bronquial principal permeable. Pulmones adecuadamente insuflados, sin imágenes de condensación ni nódulos. Finas bandas atelectásicas subsegmentarias en segmento lingular inferior y basales del LII. Superficies pleurales y pericardio sin alteraciones. Corazón de tamaño en el límite superior. Grandes vasos mediastínicos de trayecto y calibre normales. Algunas placas ateromatosas cálcicas en arco aórtico. En mediastino anterior, lateralizado a derecha, aproximadamente a 3 cm de la escotadura esternal e inmediatamente por debajo de la unión de la vena innominada, se observa una imagen nodular sólida, ovalada, bien delimitada, de 21 x 10 mm, que realza tras la administración del medio de contraste. Nódulo sólido en relación al polo inferior del lóbulo tiroideo izquierdo, de 8 mm de diámetro. No se observan linfonodos mediastínicos aumentados de tamaño. Esqueleto torácico sin lesiones.

Impresión:
Nódulo sólido en mediastino anterior que pudiera corresponder a una glándula paratiroides ectópica o a un timoma. Bandas atelectásicas en LSI y LII. Ateromatosis cálcica en arco aórtico. Nódulo en relación al LTI que impresiona corresponder a una glándula paratiroides.